Tomografía computada de tórax
Hallazgos: Contraste adecuado de la arteria pulmonar y sus ramas, no se observaron trombos. Dilatación de la arteria pulmonar, mide 32 mm. Corazón de tamaño normal, calcificación en el anillo mitral y en arterias coronarias, no se observa derrame pericárdico. No se observa derrame pleural. No se identifican linfonodos mayores de 10 mm. Aorta permeable de calibre normal, con calcificaciones parietales. Vía aérea principal permeable. Engrosamiento parietal bronquial difuso. Focos de condensación y vidrio esmerilado bilaterales parcheados, peribroncovasculares y periféricos, en todos los lóbulos, con cierto predominio medio basal, cuya extensión impresiona menor a 70% del parénquima pulmonar.. Leve enfisema pulmonar paraseptal y moderado centrolobulillar. Sin lesiones óseas de carácter agresivo. Acentuados cambios degenerativos glenohumerales.
Impresión diagnóstica: Sin evidencias de tromboembolismo pulmonar. Dilatación de la arteria pulmonar, que puede reflejar hipertensión pulmonar. Ateromatosis aortocoronaria. Neumonía multifocal con patrón altamente sugerente de Covid 19. Enfisema pulmonar.